Descripción de hallazgos: Tráquea y bronquios permeables, de calibre conservado. Parénquima pulmonar sin focos de condensación ni nódulos sospechosos. Opacidad nodular de 6 mm en el LII (imagen 102). No se observa derrame pleural. Grandes vasos del mediastino de trayecto y calibre conservado. Corazón de tamaño normal. No se observan linfonodos hiliares ni mediastínicos mayores de 10 mm. Pequeño nódulo tiroideo izquierdo de 9 mm.
Impresión diagnóstica: Pequeño nódulo pulmonar izquierdo de naturaleza indeterminada.